Descripción de hallazgos: Tubo endotraqueal con extremo distal a 2.6 cms de la carina. Catéter venoso central subclavio derecho con extremo distal insinuándose en aurícula derecha. Árbol traqueo-bronquial principal permeable. Pulmones insuflados, con focos de condensación en segmentos basales posteriores de ambos lóbulos inferiores, sin signos de cavitación actualmente. Enfisema centrilobulillar de predominio en lóbulos inferiores, mayor a derecha. Moderado derrame pleural bilateral, sin engrosamientos nodulares evidentes, de mayor cuantía respecto a examen previo. Corazón de tamaño normal. No se identifica derrame pericárdico. Grandes vasos mediastínicos de trayecto y calibre normales. Ateromatosis aórtica. No se observan linfonodos mediastínicos aumentados de tamaño. Dos nódulos tiroideo derechos, el mayor de ellos de 25 mm.
Impresión: Moderado derrame pleural bilateral, asociado a focos de condensación atelectásicas bibasales, sin signos de cavitación actual.